Tomografía computada de tórax
Hallazgos: Examen con artefacto de movimiento. Árbol traqueo-bronquial principal permeable. Foco de relleno alveolar con opacidades en vidrio esmerilado periférico en el lóbulo superior izquierdo. Tenue opacidad en vidrio esmerilado del lóbulo superior derecho. Atelectasia subsegmentarias en el segmento anterior del lóbulo superior derecho y en el segmento lingular inferior del lóbulo superior izquierdo. Se identifican dos nódulos pulmonares, uno de ubicación subpleural en el segmento posterior del lóbulo superior derecho (imagen 61), mide 3 mm y otro nódulo parcialmente calcificado en el segmento basal lateral del lóbulo inferior derecho (imagen 89), mide 3 mm. Leve derrame pleural bilateral. Superficies pleurales y pericardio sin alteraciones. No se observa derrame pericárdico. Corazón aumentado de tamaño. Grandes vasos mediastínicos de trayecto y calibre normales. Ateromatosis calcificada aortica y vasos supraaorticos. No se observan linfonodos mediastínicos, axiales, supraclaviculares aumentados de tamaño. Esqueleto torácico sin lesiones traumáticas ni infiltrativas evidentes.
Impresión: Pequeño foco de relleno alveolar en el lóbulo superior izquierdo, que pudiese estar en contexto inflamatorio-infeccioso. Nódulos pulmonares derechos, inespecíficos. Leve derrame pleural bilateral. Cardiomegalia. Ateromatosis calcificada aortica y vasos supraaorticos.